TC de tórax
Descripción de hallazgos: Tráquea y bronquios permeables. En el parénquima persisten los signos de una enfermedad pulmonar intersticial fibrosa de predominio en los lóbulos inferiores sin cambios significativos al comparar con el estudio anterior. También se observan signos de enfermedad de la vía aérea con dilatación, engrosamiento bronquial y áreas de menor atenuación, también sin cambios. No se han agregado focos condensación o nódulos. No se observa derrame pleural. Corazón y grandes vasos sin cambios. Linfonodos mediastínicos levemente aumentados de tamaño, sin variaciones significativas.
Impresión diagnóstica: Enfermedad pulmonar intersticial fibrosa y de la vía aérea secundaria a colagenopatía, sin variaciones significativas al comparar con estudio anterior.